TC de tórax
Hallazgos: Tráquea y bronquios principales permeables. No se observa focos de condensación. Pequeñas atelectasias subsegmentarias bibasales. Nódulos pulmonares bilaterales sólidos de distribución al azar, de similar tamaño respecto al estudio tomográfico previo. El nódulo mayor se encuentra en la región hiliar del lóbulo inferior derecho quey mide 21 mm de diámetro. No han aparecido nuevos nódulos. Pleuras y pericardio sin alteraciones. El corazón impresiona de tamaño normal. Grandes vasos mediastínicos de calibre y trayecto conservados. Masa cervical derecha de similar aspecto a tomografía previa, actualmente mide 34 mm de diámetro mayor. Linfonodos mediastínicos de tamaño y aspecto normal. Imágenes nodulares hepáticas hipodensas, de aspecto quístico. Foco esclerótico en cuerpo vertebral T4, sin cambios. No se observan otras lesiones óseas traumáticas ni infiltrativas evidentes.
Impresión: Nódulos pulmonares bilaterales de aspecto metastásico y masa cervical derecha, sin cambios significativos.